Informe de TC de tórax

Descripción de hallazgos:
Tráquea y bronquios principales permeables. Pulmones adecuadamente insuflados, sin imágenes de condensación. Pequeñas formaciones quísticas menores a 6 mm (Imágenes 80, 116, 207), de aspecto inespecífico. Nódulo sólido cisural izquierdo que impresiona corresponder a linfonodo. (Imagen 131). Superficies pleurales y pericardio sin alteraciones. Corazón de tamaño normal. Grandes vasos mediastínicos de trayecto y calibre normales. Pequeña calcificación parietal en el arco aórtico. No se observa linfonodos mediastínicos aumentados de tamaño. Sin lesiones óseas traumáticas ni destructivas.

Impresión:
Pequeños quistes pulmonares de aspecto inespecífico. Sin evidencia de enfisema pulmonar .